Informe de TC de tórax
Hallazgos: Al comparar con estudio anterior ha progresado el compromiso parenquimatoso bilateral con evolución a focos de relleno alveolar extensos y dilatación bronquial (lo que sugiere organización), mayores en el pulmón derecho . En el lado izquierdo llama la atención el límite neto de esta condensación en el segmento medial y en la língula, hallazgos altamente sospechosos de lesiones de compromiso actínico. Leve derrame pleural bilateral mayor a derecha. Grandes vasos mediastínicos sin cambios. No se observan signos de tromboembolismo pulmonar. No se observa compresión de estructuras vasculares. Aorta torácica de trayecto y calibre normal. Ateroesclerosis. Masa mediastínica adyacente a la región anterior de la aorta ascendente y la aurícula derecha sin variaciones significativas. Adenopatías mediastínicas sin cambios.